Informe de TC de tórax

Hallazgos:
Tráquea y bronquios permeables, de calibre conservado. Bandas atelectásicas subsegmentarias en ambos pulmones, mayor en el lado izquierdo. No se observan focos de condensación ni nódulos. No se observa derrame pleural. Grandes vasos de trayecto y calibre normal. Corazón de tamaño normal. Pericardio sin alteraciones. Linfonodos hiliares y mediastínicos normales. No se observan evidentes lesiones óseas. Cambios degenerativos de columna dorsal.